TC de tórax

Hallazgos:
Leve artefacto por movimiento respiratorio, que degrada la calidad de imagen. Árbol traqueobronquial principal permeable. Leve enfisema centrolobulillar y paraseptal. No se observa condensaciones ni nódulos sospechosos. Aumento de atenuación en vidrio esmerilado en el segmento basal medial del lóbulo inferior izquierdo que impresiona estar adyacente a prominentes osteofitos T8-T9 y T9-T10. No se observa elementos de enfermedad pulmonar intersticial. Superficies pleurales sin alteraciones, sin derrame. Adenopatías paratraqueales superiores e inferiores derechas de hasta 15 mm, axilares y retropectorales bilaterales de hasta 22 mm. Grandes vasos mediastínicos de trayecto normal. El tronco de la arteria pulmonar mide 32 mm. Corazón de tamaño normal. Leve derrame pericárdico. Estructuras óseas torácicas sin lesiones destructivas. Espondilosis multisegmentaria dorsal baja. Pequeña hernia hiatal por deslizamiento.

Impresión:
Adenopatías mediastínicas derechas, axilares y retropectorales bilaterales. Dilatación del tronco arterial pulmonar. Leve enfisema pulmonar. Leve derrame pericárdico. Pequeña hernia hiatal.